Tomografía computada de tórax

Descripción de hallazgos:
Progresión de neumonía versus tromboembolismo pulmonar, neumonía SARS COV 2, se cuenta con tomografía del 1 de mayo de 2020. Hallazgos. Contraste adecuado de arteria pulmonar y sus ramas, no se observaron defectos de llenado que sugieran trombos. Tronco de la arteria pulmonar de calibre normal. Corazón de tamaño normal, no se observa derrame pericárdico. Calcificación en los velos de la válvula aórtica. Aorta torácica permeable de calibre normal, con placas de ateroma parcialmente calcificadas parietales. No se observaron adenopatías. Leve derrame pleural derecho, no presente en examen previo. Tiroides aumentada de tamaño, con nódulos calcificados bilaterales. Ascenso de la cúpula frénica derecha. Vía aérea principal permeable, con algunas secreciones en el lumen de la tráquea. No se observa focos de condensación. Atelectasia parcial de los segmentos basales del lóbulo inferior derecho. Imágenes lineales y reticulares periféricas pulmonares bilaterales con predominio basal, asociadas a algunas escasas bronquiolectasias por tracción. Quistes aéreos en el segmento lateral del lóbulo medio, subpleurales, inespecíficos. Tenue vidrio esmerilado periférico en los segmentos apicoposterior de lóbulo superior izquierdo y apical del lóbulo superior derecho. Secuelas de fracturas costales anteriores. Acuñamiento de cuerpo vertebral L1, con pérdida del alineamiento del muro posterior vertebral. Signos de daño hepático crónico.

Impresión diagnóstica:
Sin evidencias de tromboembolismo pulmonar. Aparición de leve derrame pleural derecho. Enfermedad pulmonar difusa con algunos elementos de fibrosis, con patrón de probable neumonía intersticial usual. Pequeños focos de vidrio esmerilado en lóbulos superiores, que pueden corresponder a infección o a exacerbación. Ateromatosis aórtica. Bocio nodular.